Informe de TC de tórax

Hallazgos:
Árbol traqueobronquial principal permeable. Leve engrosamiento bronquial difuso. Bronquiectasias cilíndricas basales, algunas con impactaciones mucosas y pequeñas opacidades peribronquiolares periféricas. Parénquima pulmonar sin evidencias de enfermedad pulmonar difusa. Opacidad nodular en vidrio esmerilado 10 mm en segmento lateral del lóbulo medio (imagen 213), no presente en examen previo. Superficies pleurales sin alteraciones. Corazón de tamaño normal. Grandes vasos mediastínicos de calibre y trayecto normal. No se observa linfonodos mediastínicos aumentados de tamaño, la mayoría está calcificado. No se observa lesiones óseas destructivas. Dilatación de la vía biliar extrahepática sin cambios, mide 15 mm y se afina progresivamente a distal sin un factor obstructivo evidente.

Impresión:
Opacidad nodular en vidrio esmerilado del lóbulo medio, de naturaleza indeterminada, se sugiere controlar en 6 a 12 meses. Bronquiectasias bilaterales.